Informe de TC de tórax

Hallazgos:
Tráquea y bronquios principales permeables. Condensación y atelectasia de gran porción de los lóbulos inferiores, en su espesor se observa algunas imágenes redondeadas hipodensas de hasta 12 mm, inespecíficas. Derrame pleural bilateral, de carácter moderado. Algunos focos de vidrio esmerilado en lóbulos inferiores y en los aspectos posteriores del lóbulo superior derecho, asociados a pequeños focos de condensación. Atelectasia parcial de língula y lóbulo medio. No se observa nódulos mayores de 4 mm. Superficie pericárdica sin alteraciones. Corazón de tamaño normal. Grandes vasos mediastínicos de calibre y trayecto conservado. Ateromatosis aortica y del tronco braquiocefálico calcificada. No se observa linfonodos mediastínicos mayores de 10 mm de diámetro menor. En el tercer arco costal posterior derecho se identifica foco esclerótico de 11 mm, con densidad de hasta 1125 UH, que pudiese corresponder a foco de enostosis. Nódulos tiroideos izquierdos, el mayor de 18 mm. Ascitis moderada. Aumento de densidad del tejido adiposo subcutáneo de la pared toracoabdominal compatible con edema.

Impresión:
Derrame pleural bilateral moderado. Condensación y atelectasia de lóbulos inferiores. Focos de vidrio esmerilado y pequeños focos de condensación en lóbulo superior derecho, sugerentes de compromiso inflamatorio-infeccioso. Ateromatosis aortica. Ascitis. Nódulos tiroideos izquierdos.